Tomografía computada de tórax

Hallazgos:
Árbol traqueo-bronquial principal permeable. Bandas pleuroparenquimatosas en el segmento apical del lóbulo superior derecho. No se observa imágenes de condensación ni nódulos pulmonares mayores de 5 mm. Superficies pleurales y pericardio sin alteraciones. Corazón de tamaño normal. Grandes vasos mediastínicos de trayecto y calibre normales. No se observa linfonodos mediastínicos aumentados de tamaño. Esqueleto torácico sin lesiones traumáticas ni infiltrativas evidentes.

Impresión diagnóstica:
Examen sin hallazgos sugerentes de diseminación torácica.